TC de tórax

Descripción de hallazgos:
Árbol tráqueo-bronquial principal permeable. Banda atelectásica en el segmento apicoposterior del lóbulo superior izquierdo. Derrame pleural bilateral, mayor a izquierda. Corazón aumentado de tamaño, con calcificación parietal de las coronarias. Cambios postquirúrgicos en mediastino anterior, con neumomediastino y leve cantidad liquido en relación a la emergencia de los vasos supraaorticos. No identifico alteración de la atenuación del tejido adiposo mediastinico. Grandes vasos mediastínicos de trayecto y calibre normal. Calcificación parietal en origen y arco aortico No se observa linfonodos mediastínicos aumentados de tamaño. Estereotomía dehiscente , enfisema subcutáneo y clips quirúrgicos en región esternal. Línea venosa yugular izquierda con extremo en tronco venoso braquiocefálico izquierdo. Línea venosa yugular derecha con extremo en vena cava superior. Tubo enteral avanzado a estomago.

Impresión diagnóstica:
Cambios postquirúrgicos en mediastino anterior. Esternotomía dehiscente. Derrame pleural bilateral, mayor a izquierda.